TC de tórax

Descripción de hallazgos:
Árbol tráqueo-bronquial principal permeable. No se observan imágenes de condensación. Nódulos pulmonares bilaterales de 9 y 4 mm en los segmentos basales lateral y anterior del lóbulo inferior derecho, respectivamente (imagen 107 y 88), de 4 mm en el segmento anterior del lóbulo superior izquierdo (imagen 44), de 5 mm en la língula (imagen 113) y de 4 mm en el segmento superior del lóbulo inferior izquierdo (imagen 78). Leve enfisema pulmonar paraseptal Superficies pleurales y pericardio sin alteraciones. No se observa derrame pleural. Corazón de tamaño normal. Extensa calcificación del plano valvular aórtico y de vasos coronarios. El score de calcio de la válvula aórtica es de 6172 UA. Dilatación de la aorta ascendente, que alcanza los 48 mm de diámetro. Muy finas calcificaciones en el aspecto posterior de la aorta ascendente, en aorta descendente abdominal y en el origen de la arteria subclavia izquierda. No se observa linfonodos mediastínicos aumentados de tamaño. No se identifican lesiones de carácter agresivo en el esqueleto torácico. Aumento difuso de tamaño de la glándula tiroides.

Impresión:
Nódulos pulmonares bilaterales, de naturaleza indeterminada, con nódulo de mayor tamaño en el lóbulo inferior derecho. Se sugiere controlar en 3 a 6 meses. Signos de valvulopatía aórtica. Dilatación de la aorta ascendente. Ateromatosis cálcica aortocoronaria. Bocio difuso.